Tomografía computada de tórax

Descripción de hallazgos:
Examen con artefactos por movimiento, lo que disminuye la calidad de las imágenes. Árbol traqueo-bronquial principal permeable con algunas secreciones mucosas en la tráquea distal. Cánula de traqueostomía bien posicionada, con extremo distal a 50 mm de la carina. Pulmones hipoinsuflados, con áreas en patrón de atenuación en mosaico secundario a hipoinsuflación pulmonar. Atelectasias subsegmentarias bibasales. No se observan imágenes de condensación ni nódulos pulmonares mayores de 5 mm. Superficies pleurales y pericardio sin alteraciones. Corazón de tamaño normal. Grandes vasos mediastínicos de trayecto y calibre conservado. No se observan linfonodos mediastínicos aumentados de tamaño. Esqueleto torácico sin lesiones de aspecto agresivo. Ginecomastia nodular bilateral. Sonda de gastrostomía ingresando por la curvatura mayor del estómago y nódulos calcificados perihepáticos de aspecto residual.

Impresión diagnóstica:
Atelectasias subsegmentarias bibasales. Ginecomastia bilateral.